TC de tórax
Descripción de hallazgos: Aorta torácica de calibre y trayecto conservados en todos sus segmentos. Medidas de la aorta: Segmento Medida (mm) Anillo valvular aórtico 22 Porción sinusal 37 Unión sino-tubular 26 Aorta ascendente proximal 24 Arco aórtico 24 Istmo 20 Aorta descendente 20 Aorta infradiafragmática 18 No se observan formaciones aneurismáticas, zonas estenóticas ni signos de disección. Válvula aórtica de morfología tricúspide. Tronco de la arteria pulmonar de 25 mm de diámetro, sin defectos luminales sugerentes de trombos en ramas principales ni segmentarias. Corazón de tamaño normal. No se observan linfonodos mediastínicos aumentados de tamaño. No hay evidencia de derrame pleural o pericárdico. Árbol traqueo-bronquial principal permeable. Pulmones regularmente insuflados. Opacidad focal en vidrio esmerilado del segmento inferior de la língula de aproximadamente 20 mm . Atelectasia subsegmentarias en língula. Clip quirúrgico en el segmento apical del lóbulo superior derecho. No se observan focos de condensación ni nódulos pulmonares sólidos mayores de 4 mm.
Impresión: Pequeña opacidad focal en vidrio esmerilado en la língula, con mayor probabilidad inflamatoria. Atelectasia parcial lingular inferior.